Hallazgos: Tubo endotraqueal con su extremo distal a 21 mm de la carina, en situación baja. Vía aérea central distal al tubo traqueal, permeable. Se han resuelto en gran parte las imágenes de atelectasia de la língula y también han disminuido las del lóbulo medio. Mayor compromiso atelectásico del lóbulo inferior izquierdo, persistiendo sólo algunas áreas del segmento superior insufladas. También ha aumentado el compromiso atelectásico del lóbulo inferior derecho, particularmente de los segmentos basales. Las opacidades nodulares no muestran cambios significativos. Derrame pleural bilateral que no ha variado significativamente, siendo mínimo a derecha y leve - moderado a izquierda. Corazón y grandes vasos mediastínicos sin cambios. No se observa derrame pericárdico significativo. Fracturas en arcos costales anteriores bilaterales, sin cambios Vías venosas centrales izquierdas con extremos en vena cava superior. Sonda enteral avanzada infradiafragmática. Resto del estudio sin cambios.
Impresión diagnóstica: Resolución y disminución significativa del compromiso atelectásico de la língula y del lóbulo medio respectivamente. Aumento de las atelectasias en ambos lóbulos inferiores. Derrame pleural izquierdo, sin cambios. Estabilidad de los nódulos pulmonares.